Informe de TC de tórax
Descripción de hallazgos: Vía aérea principal permeable. Mínima dilatación bronquiolar en lóbulo medio y lóbulo inferior derecho. No se observa focos de condensación. Pequeños nódulos pulmonares bilaterales, el de mayor tamaño se ubica en el segmento basal posterior del lóbulo inferior derecho y mide 5 mm, los otros son menores a 3 mm, sin cambios. Superficies pleurales y pericárdicas sin alteraciones. Corazón de tamaño normal. Calcificaciones en arterias coronarias. Grandes vasos mediastínicos de calibre y trayecto conservado. Pequeñas calcificaciones aórticas. No se observa linfonodos mediastínicos mayores de 10 mm de diámetro menor. No se observa lesiones traumáticas ni destructivas evidentes.
Impresión: Pequeños nódulos pulmonares bilaterales, sin cambios respecto a examen previo.